Informe de TC de tórax
Hallazgos: Vía aérea principal permeable. Retículo de distribución periférica , asociado a bronquiectasias - bronquioloectasias por tracción, con tenues áreas de vidrio esmerilado en las mismas zonas y algunos incipientes focos de panal bibasales, estos hallazgos tienen una distribución apico-basal. No se observan focos de condensación ni nódulos pulmonares mayores de 5 mm. Sin derrame pleural. Grandes vasos mediastínicos de calibre normal. Ateromatosis calcificada aórtica. No se observan linfonodos mediastínicos aumentados de tamaño. Linfonodo de 5 mm en la cadena mamaria interna izquierda. Corazón de tamaño normal, sin derrame pericárdico. Dos nódulos tiroideos derechos de hasta 6 mm. Esqueleto óseo sin lesiones de aspecto agresivo.
Impresión diagnóstica: Enfermedad pulmonar difusa con elementos de fibrosis y patrón consistente con UIP. Nódulos tiroideos derechos. Ateromatosis aórtica .